TC de tórax

Hallazgos:
Árbol traqueo bronquial principal permeable. Pulmones sin imágenes de condensación ni nódulos mayores a 4 mm. Superficies pleurales y pericardio sin alteraciones. Corazón de tamaño normal. Grandes vasos mediastínicos de trayecto y calibre normales. No se observan linfonodos mediastínicos aumentados de tamaño. Leve aumento del diámetro antero - posterior del hemitórax izquierdo en comparación con el derecho, asociado a leve inclinación esternal hacia la derecha, con una angulación de aproximadamente 23° respecto al plano horizontal. Índice de Haller dentro de límites normales (menor de 2.5). Discreto aumento de la cifosis dorsal.

Impresión:
Examen sin hallazgos significativos.